TC de tórax
Descripción de hallazgos: Vía aérea principal permeable. Han disminuido los focos de condensación peribroncovasculares del lóbulo superior izquierdo y el engrosamiento septal, su lugar sólo persiste tenue vidrio esmerilado pero han aparecido focos de condensación peribroncovasculares en el segmento apical del lóbulo superior derecho y otro periféricos en la língula y segmento posterior del lóbulo superior derecho. Hidroneumotórax bilateral, a ambos lados ha aumentado discretamente el derrame pleural y disminuido el neumotórax. Contenido hiperdenso en posición declive del derrame pleural derecho. Sonda enteral en el antro gástrico, supradiafragmática. Grandes vasos mediastínicos permeables y de calibre normal. No se observa colecciones mediastínicas ni neumomediastino. Adenopatía paratraqueal inferior derecha de 13 mm. Disminución del enfisema partes blandas infraclavicular derecho. Se han retirado los drenajes pleurales derechos. Aumento de densidad de las partes blandas de la pared torácica derecha, posiblemente por edema. Resto sin los hallazgos significativos que consignar.